TC de tórax

Descripción de hallazgos:
Árbol tráqueo-bronquial principal permeable. Grandes vasos mediastínicos de trayecto y calibre normal. Pulmones regularmente insuflados, sin imágenes de condensación. Pequeña imagen quística con contenido aéreo, de 6mm en el tercio superior de pulmón derecho. Derrame pleural izquierdo de moderada cuantía asociado a atelectasia del lóbulo inferior ipsilateral. Leve cantidad de derrame pleural derecho, asociado a bandas atelect{asicas basales posteriores. Linfonodos mediastínicos de tamaño dentro de límites normales. Corazón levemente aumentado de tamaño, sin signos de derrame pericárdico.

Impresión:
Derrame pleural izquierdo de moderada cuantía, asociado a atelectasia, probablemente pasiva, del lóbulo inferior izquierdo. Derrame pleural derecho, de leve cuantía, asociado a banda atelectasica.